INFORME DE TC DE TÓRAX

DESCRIPCIÓN DE HALLAZGOS:
Vía aérea principal permeable. Bronquio traqueal derecho para el segmento apical del lóbulo superior. No se observa imágenes de condensación. Atelectasias subsegmentarias en lóbulos inferiores, algo mayores a derecha. Granuloma calcificado en el LSD No se observa derrame pleural ni neumotórax. Grandes vasos mediastínicos de calibre normal. Corazón de tamaño normal. Leve derrame pericárdico. Linfonodos mediastinicos e hiliares de tamaño normal.

IMPRESIÓN:
Sin signos de diseminación secundaria en el tórax. Leve derrame pericárdico.